Informe de TC de tórax

Descripción de hallazgos:
Examen técnicamente adecuado, con apropiada opacificación de la arteria pulmonar y sus ramas. No se observan defectos de llenado de las ramas de la arteria pulmonar compatibles con trombos. El tronco de la arteria pulmonar mide 27 mm de diámetro. Cámaras cardiacas de tamaño conservado, con relación VD/VI < 1. Grandes vasos mediastínicos de trayecto y calibre normal. Leve ateromatosis aórtica y de vasos supraórticos. Árbol traqueo-bronquial principal permeable, con aparente solución de continuidad de la pared posterior del segmento inferior de la tráquea y del bronquio fuente izquierdo. Neumomediastino que se extiende desde aproximadamente el nivel de T7, hasta las porciones visibles del cuello, disecando los compartimentos visceral y carotideos. Tubo traqueal con extremo distal a 15 mm de la carina. Progresión de compromiso pulmonar, con aumento de los focos de condensación, de predominio bibasal. Derrame pleural derecho de escasa cuantía. Pericardio sin alteraciones. No se observan linfonodos mediastínicos aumentados de tamaño. Esqueleto torácico sin lesiones de aspecto destructivo.

Impresión:
Examen sin evidencias de tromboembolismo pulmonar Neumomediastino posterior con extensión cervical a los compartimentos visceral y carotideos. Neumonía por COVID-19 con progresión del compromiso pulmonar bilateral. Escaso derrame pleural derecho. Resto sin cambios significativos.